Tomografía computada de tórax
Hallazgos: Vía aérea principal permeable. Leve dilatación bronquial en lóbulos inferiores. Focos de relleno alveolar peribroncovasculares en la porción basal del lóbulo medio y segmento basal medial del lóbulo inferior derecho. Nódulos de 3 y 4 mm en el segmento anterior del LID (imágenes 190 y 197), nódulo subpleural de 4 mm en el segmento basal lateral del LII (imagen 201), nódulo pulmonar de 3 mm en el segmento posterior del LII (imagen 178). Nódulo de 4 mm en el segmento basal anteromedial del lóbulo inferior izquierdo (204). Corazón aumentado de tamaño. Grandes vasos mediastínicos de tamaño y calibre conservados. Placas de ateroma calcificadas y otras hipodensas en la aorta. No se observa linfonodos mediastínicos aumentados de tamaño. Esqueleto torácico sin lesiones traumáticas ni destructivas. Hernia diafragmática posterior derecha con contenido adiposo.
Impresión: Nódulos pulmonares bilaterales de naturaleza indeterminada. Pequeños focos de relleno alveolar basales derechos, que puede ser de origen inflamatorio - infeccioso. Escasas bronquiectasias bibasales. Ateromatosis aórtica y coronaria.